Tomografía computada de tórax

Hallazgos:
Árbol traqueo-bronquial principal permeable. Pulmones hipoinsuflados. Atelectasia completa del segmento posterior y anterior del LSD, del LM y del LID. En el espesor del pulmón colapsado se observa una imagen ovalada hiperdensa (70 UH) de 19 mm, inespecífica. Severo derrame pleural derecho de contenido heterogéneo, en su porción declive presenta imágenes hiperdensas (65 UH) sugerentes de coágulos. No se observan imágenes de condensación ni nódulos sospechosos en el lóbulo izquierdo ni segmento superior del LSD. No se identifica derrame pleural izquierdo. Corazón de tamaño normal. Calcificaciones coronarias. No se observa derrame pericárdico. Grandes vasos mediastínicos de trayecto y calibre normales. Calcificaciones parietales de la aorta. No se observan linfonodos mediastínicos ni axilares aumentados de tamaño. Lesión osteolítica redondeada de 32 mm en el cuerpo vertebral de T11.

Impresión diagnóstica:
Severo derrame pleural derecho con imágenes sugerentes de coágulos, asociado a atelectasia completa casi total del lóbulo pulmonar derecho, inespecífica. Lesión osteolítica del cuerpo vertebral de T11, de aspecto agresivo. Ateromatosis aortocoronaria.